TC DE TÓRAX

ANTECEDENTES:
TVP femoral en Marzo del 2018.

HALLAZGOS:
Tráquea y bronquios permeables. Leve engrosamiento bronquial central bilateral. Pequeña cicatriz parenquimatosa en el segmento apicoposterior izquierdo. No se observan focos de condensación o nódulos sospechosos. Escasas opacidades lineales periféricas en el lóbulo medio y lóbulo inferior derecho, inespecíficas. No se observa derrame pleural. Arteria pulmonar de calibre conservado. En la arteria para el lóbulo inferior derecho se observa un pequeño defecto de llene periférico en relación a la división para los segmentos basales, lineal, compatible con un trombo. En el resto de la circulación pulmonar no se observan defectos de llene. Aorta torácica trayecto y calibre normal con placas de ateroma en el calcificadas en el cayado aórtico y aorta descendente. Corazón de tamaño normal. La relación VD - VI es menor de 1. No se observan adenopatías hiliares o mediastínicas. Estructura ósea sin lesiones destructivas o infiltrativas.

IMPRESIÓN:
Examen sin hallazgos sugerentes de enfermedad neoplásica en el tórax. Pequeño trombo periférico en la bifurcación de la arteria para el lóbulo inferior derecho que debe ser residual y relacionado con la TVP previa.